TC de tórax
Hallazgos: Se cuenta con una serie de exámenes previos para comparar, último de agosto de agosto 2009. Volúmenes pulmonares conservados, sin identificarse áreas de opacidades en vidrio esmerilado, focos de condensación, así como tampoco nódulos ni masas intraparenquimatosas. Tráquea y bronquios fuentes de trayecto y calibre conservado. Corazón y grandes vasos de aspecto tomográfico habitual. No se identifican adenopatías mediastínicas, hiliares ni axilares. No hay signos de derrame pleural ni pericárdico.
Impresión: Control de Ca testicular operado, sin signos de diseminación secundaria intratorácica.